INFORME DE TC DE TÓRAX

HALLAZGOS:
Árbol traqueobronquial principal permeable. No se identifican focos de condensación ni nódulos pulmonares de aspecto sospechoso. Superficies pleurales y pericárdica sin alteraciones. Corazón de tamaño normal. Grandes vasos mediastínicos de trayecto calibre normal. Se identifican algunos linfonodos subcarinales calcificados. No se identifican linfonodos mediastínicos mayores de 10 mm, tampoco se ven se observan neumomediastino. No se observan lesiones óseas de aspecto agresivo. Tornillos de anclaje en la cabeza humeral izquierda.

IMPRESIÓN:
Examen sin hallazgos patológicos y sin evidencias de cuerpo extraño radio opaco